TC de tórax

Descripción de hallazgos:
Árbol tráqueo-bronquial principal permeable. Pulmones bien insuflados, sin sombras de condensación No se observa imagenes sugerentes de compromiso pulmonar intersticial. Nódulo paracisural de 2 mm de diámetro en el lóbulo medio sin variaciones. En el presente control se ha hecho evidente nodulo de 3 mm en el segmento superior del lobulo inferior izquierdo, de similar tamaño que en examen anterior. No se observa derrame pleural. No se observa linfonodos mediastínicos aumentados de tamaño. Corazón de tamaño normal. Grandes vasos mediastínicos de trayecto y calibre normal. Timo en mediastino anterior no ha variado de tamaño.

Impresión:
Control de ESP sin variaciones respecto de examen previo.